Tomografía computada de tórax

Descripción de hallazgos:
Árbol traqueo-bronquial principal permeable. Pulmones adecuadamente insuflados, sin condensaciones. No se observan nódulos pulmonares mayores a 4 mm. Superficies pleurales y pericardio sin alteraciones. Corazón de tamaño normal. Grandes vasos mediastínicos de calibre y trayecto conservado. El tronco de la arteria pulmonar mide 26 mm, la aorta ascendente 28 mm y la aorta descendente 21 mm. No se observan linfonodos mediastínicos aumentados de tamaño. En ventana ósea se observan fracturas antiguas costales en arcos anteriores izquierdos de la 3° a la 6° costilla y en arcos posteriores izquierdos de la 6° y 7° Nódulo hepático hipodenso de 28 mm de diámetro en el lóbulo izquierdo, con aspecto de quiste. Nódulo renal izquierdo cortical exofítico de 3 cm que se sugiere estudiar dirigidamente.

Impresión diagnóstica:
Fracturas antiguas costales. Nódulo sólido renal izquierdo que se sugiere estudiar dirigidamente. Quiste hepático.